Descripción de hallazgos:
Vía aérea central permeable. Escasas secreciones traqueales alta. Cánula de traqueostomía bien situada. Significativa regresión de la extensión del compromiso parenquimatoso pulmonar global, persistiendo focos de condensación retráctiles y bandas parenquimatosas gruesas de predominio periférico que se asocian a bronquielectasias y distorsión de la arquitectura en segmentos medio-superiores, con algunas áreas sugerentes de panalización. En segmentos inferiores destaca extenso retículo y engrosamiento septal intralobulillar, de predominio peribroncovascular, con tenues opacidades vidrio esmerilado difuso, asociada a marcada distorsión de la arquitectura y dilataciones bronquiales. Bandas parcialmente calcificadas, de aspecto cicatricial, en segmentos apicales sin cambios. Han aparecido lesiones quísticas tabicadas en el ápice derecho y adyacentes a la pleura mediastínica derecha, sugerentes de barotrauma. Corazón de tamaño normal. Calcificaciones coronarias y en el plano valvular aórtico. Discreto derrame pericárdico de menor cuantía. Grandes vasos mediastínicos de calibre normal. Calcificaciones parietales aórticas y supraaórticas. Menor tamaño de las adenopatías mediastínicas, actualmente menor a 10 mm. Superficies pleurales sin alteraciones. Catéter venoso de inserción periférica derecho con extremo distal en vena cava superior. Sonda enteral con extremo distal en esófago distal. No se observa lesiones óseas de aspecto agresivo. Fracturas costales izquierda consolidadas. Resto del estudio sin cambios.

Impresión:
Regresión parcial del compromiso parenquimatoso pulmonar, con características imagenológicas actuales correspondientes a la etapa fibrótica o tardía del síndrome de distrés respiratorio agudo. Aparición de lesiones quísticas multitabicadas a derecha, sugerentes de barotrauma. Resolución del derrame pleural bilateral y discreto derrame pericárdico, de menor cuantía. Menor tamaño de las adenopatías mediastínicas. Resto sin cambios significativos que consignar.